TC de tórax

Hallazgos:
Dos prótesis endovascular en aorta torácica descendente con un cerclaje superior a 58 mm de la arteria subclavia izquierda y cerclaje inferior a 73 mm del origen del tronco celiaco. La aorta ascendente presenta un diámetro de 35 mm y la descendente presenta un diámetro máximo de 36 mm (previamente medía 34 mm). Ya no se observa imagen de hematoma aórtico periprotésico. Vasos supraaórticos de calibre conservado y permeables. Tronco de la arteria pulmonar de adecuado calibre. Cavidades cardiacas sin alteraciones. Parénquima pulmonar de adecuada densidad. No se observan focos de condensación ni derrame pleural. Nódulo calcificado de 4 mm en el segmento basal medial del lóbulo inferior derecho. Ateromatosis aórtica. Dilatación aneurismática de 8 mm en tronco celiaco. Flap de disección arteria iliaca izquierda. Ambos hallazgos sin cambios. Arteria mesentérica superior e inferior de adecuado calibre y permeables. Glándula suprarrenal izquierda prominente, sin variaciones.

Impresión diagnóstica:
Control de prótesis endovascular aórtica.